TC de tórax
Hallazgos: Vía aérea principal permeable. No se observan focos de condensación. Enfisema pulmonar centrolobulillar en lóbulos superiores. Nódulo sólido de 14 x 12 mm en segmento apicoposterior del lóbulo superior izquierdo (previamente medía 13 x 10 mm). No se observa derrame pleural ni neumotórax. Persiste masa sólida en mediastino superior izquierdo, que mide aproximadamente 32 x 22 mm, que engloba parcialmente la arteria subclavia y sus ramas adyacentes, sin variaciones de tamaño respecto a examen previo. Grandes vasos mediastínicos de trayecto y calibre conservado, con placas de ateroma parietales aórticas calcificadas y en troncos supraaórticos. El tronco de la arteria pulmonar mide 32 mm. Corazón de tamaño normal. Calcificaciones en arterias coronarias. Linfonodos mediastínicos y retrocrurales sin cambios. Catéter venoso yugular derecho con extremo en aurícula derecha. Nódulo mamario izquierdo calcificado sin variaciones.
Impresión diagnóstica: Leve aumento de tamaño del nódulo pulmonar izquierdo. Masa mediastínica superior izquierda y adenopatías mediastínicas estables en tamaño. Enfisema pulmonar. Aumento de calibre de la arteria pulmonar. Ateromatosis cálcica aórtica de troncos supraaórticos y de arterias coronarias.